TC de tórax

Hallazgos:
Persisten las imágenes de enfermedad intersticial, sin cambios de significación al comparar con exámenes anteriores. No se han agregado focos de condensación o mayores signos de fibrosis. Los nódulos pulmonares bilaterales observados en estudio previo permanecen estables. Corazón de tamaño conservado. Pericardio sin alteraciones. Linfonodos mediastínicos normales. Aterosclerosis aórtica y coronaria. Leve dilatación de aorta ascendente. Cambios quirúrgicos en la región mamaria izquierda

Impresión diagnóstica:
Enfermedad pulmonar difusa sin cambios significativos. Nódulos pulmonares estables. Dilatación leve de aorta ascendente.